TC DE TÓRAX

DESCRIPCIÓN DE HALLAZGOS:
Árbol tráqueo-bronquial principal permeable. Grandes vasos mediastínicos de trayecto y calibre normal. Pulmones bien insuflados, sin imágenes de condensación. Nodulo solido de 3 mm en el segmento anterior del LSI (imagen 88) Nódulo solido de 3 mm, en lóbulo medio paracisural (imagen 112). que puede corresponder a un linfonodo. No se observa derrame pleural. No se observa linfonodos mediastínicos aumentados de tamaño. Corazón de tamaño normal.

IMPRESIÓN:
Pequeños nodulos pulmonares de naturaleza indeterminada.